TOMOGRAFÍA COMPUTADA DE TÓRAX

HALLAZGOS:
Examen técnicamente adecuado, con buena opacificación de la arteria pulmonar y sus ramas. No se observan defectos de llene en el árbol arterial pulmonar compatibles con trombos. Tronco de la arteria pulmonar de 24 mm de diámetro. Cardiomegalia a expensas de las cavidades derechas. Válvula protésica aórtica. Grandes vasos mediastínicos sin alteraciones. Placas parietales marginales calcificadas en porciones ascendente, arco y descendente de la aorta, y en origen de vasos supraaórticos. No se observan linfonodos mediastínicos aumentados de tamaño. Superficies pleurales sin alteraciones. Severo derrame pericárdico y algunas burbujas aéreas en el tejido adiposo epipericárdico. Árbol traqueo-bronquial principal permeable. Pulmones poco insuflados, sin imágenes de condensación ni nódulos. Derrame pleural bilateral, leve a derecha y leve-moderado a izquierda, con atelectasias pasivas subsegmentarias bibasales. En base pulmonar izquierda se aprecian tenues opacidades en vidrio esmerilado subyacentes a las atelectasias. Esqueleto torácico sin lesiones infiltrativas evidentes. Suturas de esternotomía continuas, en línea media.

IMPRESIÓN:
Examen sin evidencias de tromboembolismo pulmonar. Severo derrame pericárdico. Derrame pleural bilateral mayor a izquierda con atelectasias pasivas bibasales.